Hallazgos:
Árbol traqueo-bronquial principal permeable, con engrosamiento difuso de las paredes traqueo-bronquiales. No se observa focos de condensación. Nódulos de 3 mm en el segmento superior del lóbulo inferior izquierdo (imagen 130) y en el segmento basal posterior del mismo lóbulo (imagen 182), sin cambios con respecto al estudio previo. No han aparecido nuevos nódulos. Leve enfisema paraseptal. Superficies pleurales y pericárdica sin alteraciones. Corazón de tamaño normal. Calcificación en el anillo mitral. Nódulo hiperdenso de 9 mm en el tejido adiposo paracardíaco izquierdo, inespecífico. Grandes vasos mediastínicos de calibre y trayecto normales. Placas de ateroma calcificadas en el arco aórtico y en las arterias coronarias. Menor representación de la vena yugular interna derecha y del tronco venoso braquiocefálico derecho, similar al estudio previo. No se observan linfonodos mediastínicos aumentado de tamaño. Esqueleto torácico sin lesiones infiltrativas. Secuelas de fracturas costales anteriores derechas. Reservorio de quimioterapia en la región pectoral derecha y catéter con extremo distal de la vena cava superior. Pequeños nódulos tiroideos hipodensos. Pequeña hernia hiatal por deslizamiento.

Impresión diagnóstica:
Nódulos pulmonares izquierdos, estables. Ateromatosis aorto-coronaria. Trombosis venosa crónica yugular interna y braquiocefálica a derecha. Enfisema pulmonar leve.